TC de tórax
Descripción de hallazgos: En el territorio vascular pulmonar no se observan defectos de llene que sugieran trombo embolismo. El tronco de la arteria pulmonar mide 3.3 cm. La relación ventrículo derecho-ventrículo izquierdo es menor de 1. Corazón aumentado de tamaño a expensas principalmente del ventrículo izquierdo. No se observa derrame pericárdico. Aorta de calibre normal con placas de ateroma calcificadas. Calificaciones parietales en las coronarias. No se observa linfonodos hiliares o mediastínicos aumentados de tamaño. Tráquea y bronquios permeables. Moderado derrame pleural bilateral asociado a condensación y disminución de volumen en ambos lóbulos inferiores. Leve condensación subpleural en el lóbulo superior izquierdo adyacente a la cisura. No se observan nódulos pulmonares.
Impresión diagnóstica: Examen sin evidencias de tromboembolismo . Corazón aumentado de tamaño, a expensas principalmente del ventrículo izquierdo. Derrame pleural bilateral asociado a condensación atelectásica de los lóbulos inferiores.